Informe de TC de tórax
Hallazgos: Aorta ascendente de trayecto y calibre conservado. Se observa una prótesis aórtica con extremo proximal a 3,5 cm del origen de la subclavia izquierda y distal en el tercio inferior de la aorta descendente. La prótesis se observa amplia de calibre conservado. En la zona de sutura proximal se observa un trombo medial adherido a la pared de 11 mm de diámetro. En la aorta ascendente nativa distal se observan placas de ateroma gruesas y de paredes regulares, sin signos de ulceración. No hay evidencia de pseudoaneurisma. Catéter venoso yugular izquierdo con extremo en vena cava superior. Disminución de calibre de la vena yugular interna izquierda. Catéter venoso yugular derecho con evidencia de trombosis adyacente a su inserción, y en el extremo distal que se observa adyacente al origen de la vena cava superior. Arteria pulmonar de calibre conservado. Corazón de tamaño normal, sin evidencia de trombos. En el territorio vascular pulmonar se observa un defecto de llene en la arteria lingular, parcialmente definido, que sugiere un trombo a este nivel. En el resto el territorio vascular pulmonar no se observan trombos. Sonda enteral avanzada abdomen. Cambios quirúrgicos en el mediastino posterior con clips. Resección parcial de cuerpos vertebrales estabilizado con placas y tornillos. Tráquea y bronquios permeables. Un tubo de drenaje pleural derecho y dos tubos de drenaje en el lado izquierdo. El lado derecho no se observan focos de condensación, derrame pleural o neumotórax. En el lado izquierdo se observa neumotórax moderado y mínimo derrame. Leve atelectasia pasiva pulmonar izquierda adyacente a la prótesis aórtica. Enfisema pulmonar centrolobulillar. Enfisema de la pared torácica bilateral. En la periferia del bazo se observa una lesión hipodensa parcialmente delimitada aparentemente quística. Quistes hepáticos.
Impresión diagnóstica: Trombo parietal en relación al extremo proximal de la anastomosis de la prótesis aórtica. Trombosis yugular derecha. Signos de tromboembolismo pulmonar segmentario. Moderado neumotórax izquierdo. Mínimo derrame pleural. Enfisema de la pared torácica